INFORME DE TC DE TÓRAX

HALLAZGOS:
En el territorio vascular pulmonar se observan defectos de llene en arterias lobares para ambos pulmones con respeto de la arteria para el lóbulo medio, compatibles con trombos. El tronco de la arteria pulmonar principal mide 27 mm. La relación ventrículo derecho- ventrículo izquierdo es mayor de 1. Pericardio fino. Aorta con placas de ateroma en la aorta descendente. Linfonodos mediastínicos normales. Traquea y bronquios permeables, de calibre conservado. Finas bandas atelectásicas subsegmentarias basales derechas.

IMPRESIÓN DIAGNÓSTICA:
Hallazgos compatibles con tromboembolismo pulmonar con signos de sobrecarga ventricular derecha.